TC DE TÓRAX

HALLAZGOS:
Árbol traqueo-bronquial principal permeable. No observo imágenes de condensación ni nódulos mayores de 5 mm. Pequeño nódulo endobronquial en el segmento anterior del lóbulo superior izquierdo, con aspecto de tapón mucoso. Persisten las bandas atelectásicas bibasales y el leve ascenso del hemidiafragma derecho. Cisura accesoria en el lóbulo superior izquierdo, como variante anatómica. Superficies pleurales y pericardio sin alteraciones. Corazón de tamaño normal. El tronco de la arteria pulmonar mide 30 mm la aorta ascendente 39 mm. Resto de grandes vasos mediastínicos de trayecto y calibre normales. Ateromatosis de aorta descendente No se observan linfonodos mediastínicos aumentados de tamaño. Esqueleto torácico sin lesiones. Cambios degenerativos de la columna dorsal.

IMPRESIÓN:
Examen sin evidencias de diseminación de primario conocido. Ateromatosis aórtica.